Informe de TC de tórax
Hallazgos: Divertículo traqueal de 33 mm en el aspecto posterolateral derecho de la traqueal, que determina leve compresión y desplazamiento de la tráquea. No se observan niveles hidroaéreos ni engrosamiento de su pared. Árbol traqueo-bronquial de principal permeable. Otros pequeños traqueoceles en la carina y bronquio fuente derecho. Pulmones sin imágenes de condensación ni nódulos sospechosos. Superficies pleurales y pericardio sin alteraciones. Corazón de tamaño normal. Grandes vasos mediastínicos de calibre y trayecto conservados. No se observan linfonodos mediastínicos aumentados de tamaño. Esófago dilatado con contenido hidroaéreo y hernia hiatal por deslizamiento con ascenso de parte del fondo gástrico.
Impresión: Divertículo traqueal, con desplazamiento y leve compresión traqueal. Hernia hiatal.